INFORME DE TC DE TÓRAX
DESCRIPCIÓN DE HALLAZGOS: Examen técnicamente adecuado, con buena opacificación de la arteria pulmonar y sus ramas. No se observan defectos de llene en el árbol arterial pulmonar compatibles con trombos. El tronco de la arteria pulmonar mide 23 mm de diámetro. Cámaras cardíacas de tamaño conservado, con relación VD-VI menor a 1. Aorta torácica de calibre normal. Linfonodos mediastínicos menores de 10 mm. Superficies pleurales y pericardio sin alteraciones. Vía aérea principal permeable. No se observa focos de condensación. Banda atelectásica en el lóbulo superior izquierdo. Tenue patrón de atenuación en mosaico en lóbulos inferiores, inespecífico. Imagen hipodensa de bordes corticados de 11 mm en el cuerpo vertebral T11, de aspecto no agresivo.
IMPRESIÓN DIAGNÓSTICA: Examen sin evidencias de tromboembolismo pulmonar.